Tomografía computada de tórax
Descripción de hallazgos: Árbol traqueo-bronquial principal permeable. No se observa focos de condensación. Estabilidad de los nódulos pulmonares conocidos, miden hasta 4 mm, como p.ej. los ubicados en el segmento basal anteromedial del lóbulo inferior izquierdo (imagen 207), en el segmento superior del lóbulo inferior derecho (111), en língula (185). No han aparecido nuevos nódulos. No se observa derrame pleural. Corazón de tamaño normal. Superficie pericárdica sin alteraciones. Vasos mediastínicos de trayecto y calibre conservados. Calcificación aórtica. No se observa adenopatías mediastínicas ni axilares. Linfonodos retrocrurales derechos sin cambios significativos, miden hasta 6 mm. Prótesis humeral izquierda. En el esqueleto torácico no se observa lesiones destructivas.
Impresión: Estabilidad de los pequeños nódulos pulmonares.